TC de tórax

Descripción de hallazgos:
Examen técnicamente adecuado, con buena opacificación de la arteria pulmonar y sus ramas principales. No se observa defectos de llene hipodensos en el árbol arterial pulmonar compatibles con trombos. Tronco de la arteria pulmonar de 24 mm de diámetro. Cámaras cardiacas de tamaño conservado, con relación VD/VI < 1. Grandes vasos mediastínicos sin alteraciones. No se observan linfonodos mediastínicos aumentados de tamaño. No se observa neumotórax. Leve derrame pleural bilateral, laminar. No hay neumotórax. Árbol traqueo-bronquial principal permeable. Pulmones adecuadamente insuflados, sin imágenes de condensación ni nódulos sospechosos. Esqueleto torácico sin lesiones traumáticas ni infiltrativas evidentes. Incidentalmente se observa neumoperitoneo perihepático.

Impresión diagnóstica:
Examen sin evidencias de tromboembolismo pulmonar. Atelectasias bibasales.Derrame pleural laminar. Neumoperitoneo